TC de tórax
Hallazgos: Aorta torácica de calibre normal con escasa calcificación parietal. Arteria pulmonar de calibre conservado. Corazón de tamaño normal, no hay derrame pleural o pericárdico. Tráquea, vía aérea central permeables, sin lesiones luminales. Extenso compromiso pulmonar difuso caracterizado por enfisema centro lobulillar y paraseptal, aumento de la densidad del parénquima en vidrio esmerilado, imágenes de engrosamiento septal, así como engrosamiento difuso de las paredes bronquiales. No hay evidencias de bronquiectasias. Esófago torácico levemente dilatado.
Impresión diagnóstica: Los hallazgos descritos a nivel del parénquima pulmonar plantean como primera posibilidad una neumonía intersticial descamativa asociado a moderado enfisema. Alteración difusa de la vía aérea. Ateromatosis de la aorta torácica.